Informe de TC de tórax
Descripción de hallazgos: Pulmones poco insuflados. Vía aérea central principal permeable. Foco de condensación y opacidades en vidrio esmerilado que compromete el lóbulo inferior derecho, principalmente los segmentos basales, asociado a engrosamiento bronquial. También se identifican algunas pequeñas opacidades nodulares peribronquiales y de relleno en el segmento superior del lóbulo inferior izquierdo. Leve derrame pericárdico. Leve a moderado derrame pleural derecho, con densidad líquida y sin signos categóricos de loculación. Corazón aumentado de tamaño, con dilatación de aurículas. Calcificaciones en vasos coronarios. Tronco arterial pulmonar dilatado, mide 31 mm. Restantes grandes vasos mediastínicos de calibre y trayecto normal. Calcificaciones parietales en aorta y troncos supraaórticos. Arteria bronquial de 2 mm desde la aorta descendente y hacia el lóbulo inferior derecho. Algunas adenopatías mediastínicas de hasta 13 mm, en grupos paratraqueal superior e inferior derechos y subcarinales. Linfonodos axilares impresionan de características conservadas. Esqueleto torácico sin lesiones infiltrativas evidentes.
Impresión: Foco de condensación neumónico en lóbulo inferior derecho y escasas opacidades nodulares en LII , de aspecto inflamatorio infeccioso. Moderado derrame pleural derecho y leve pericárdico. Cardiomegalia, con dilatación de ambas aurículas. Ateromatosis aortocoronaria y de vasos supraaórticos. Dilatación del tronco de la arteria pulmonar. Adenopatías mediastínicas, inespecíficas.